INFORME DE TC DE TÓRAX

HALLAZGOS:
Árbol tráqueo-bronquial principal permeable. Focos de condensación en segmento apicoposterior izquierdo, cavitado, y apical derecho, ambos con áreas hipodensas sugerente de necrosis . Extensas opacidades bilaterales en vidrio esmerilado, de predominio posterior sugerente de hemorragia alveolar . Grandes vasos mediastínicos de trayecto y calibre normal. Arteria pulmonar mide 28mm. No se observa derrame pleural. No se observa linfonodos mediastínicos aumentados de tamaño. Corazón de tamaño normal.

IMPRESIÓN DIAGNÓSTICA:
Focos de condensación con necrosis-cavitacion central, compatibles con vasculitis granulomatosa. Extensa opacidad en vidrio esmerilado sugerente de hemorragia alveolar difusa, se plantea diagnostico diferencial con edema pulmonar.